INFORME DE TC DE TÓRAX
ANTECEDENTES CLÍNICOS: Neoplasia de colon. Control. Se compara con tomografías previas de febrero y junio de 2018
DESCRIPCIÓN DE HALLAZGOS: Tráquea y bronquios permeables. La pequeñas imágenes nodulares subpleurales no presentan variaciones. Persiste la opacidad en vidrio esmerilado en el lóbulo superior derecho (imagen 84), sin variaciones. Superficies pleurales normales. Aorta torácica y arteria pulmonar de calibre conservado. Aterosclerosis aórtica y de arterias coronarias. Corazón de tamaño normal. No se observan adenopatías hiliares o mediastínicas. Linfonodos cervicales inferiores y axilares normales. No se observan lesiones óseas de aspecto secundario. Nódulo tiroideo derecho de 14 mm.
IMPRESIÓN DIAGNÓSTICA: Examen sin hallazgos sugerentes diseminación en el tórax y sin cambios significativos al comparar con estudios previos.